Tomografía computada de tórax

Hallazgos:
Árbol tráqueo-bronquial principal permeable. Grandes vasos mediastínicos de trayecto y calibre normal. Pulmones bien insuflados. En base pulmonar izquierda se observa una colección intraparenquimatosa asociada a condensación heterogénea de hasta 92 mm.; de pared gruesa, irregular, con nivel hidroaéreo y paso del medio de contraste a través de trayecto fistuloso desde remanente gástrico. No se observan nódulos pulmonares. Mínimo derrame pleural basal izquierdo. Linfonodos mediastínicos e hiliares izquierdos aumentados de tamaño. Corazón de tamaño normal.

Impresión:
Colección intraparenquimatosa hidroaerea basal izquierda, por fístula desde el remanente gástrico. Leve derrame pleural.